Hallazgos:
La colección mediastínica inferior que rodea el esófago ha disminuido discretamente de tamaño, mide aproximadamente 9,1 x 3,9 cm en sus mayores dimensiones en el plano axial (en examen previo media 11,4 x 5,5 cm). Catéter tipo pigtail con extremo distal en el espesor de la colección, en su aspecto anterolateral izquierdo. El derrame pleural bilateral permanece sin cambios significativos. No se observa neumotórax. Secreciones en el lumen de la tráquea. Resto del estudio sin variaciones significativas.